Tomografía computada de tórax
Hallazgos: Árbol traqueo-bronquial principal permeable. Nódulos pulmonares bilaterales, sin cambios significativos de tamaño. A derecha el nódulo de mayor tamaño de 8 mm (imagen 79) no presenta variación. Existe un nódulo en el lóbulo superior izquierdo que ha disminuido su tamaño de 6.5 mm a 4.9 mm (imagen 62). No observo aparición de nuevos nódulos pulmonares. Las opacidades reticulares de predominio en los segmentos basales pulmonares bilaterales asociadas a bronquiolectasias por tracción no presentan cambios significativos respecto a estudio previo. No observo áreas de panalización. No observo imágenes de condensación pulmonar. Hay dos quistes del espacio aéreo en el LID, sin cambios. Las superficies pleurales no presentan alteraciones, no observo derrame. Ateromatosis calcificada de la pared aórtica, vasos supraaórticos y arterias coronarias. Aorta y arteria pulmonar de calibre normal. Leve dilatación arteria bronquial izquierda. Corazón de tamaño normal. Electrodos de marcapasos cuyos extremos distales están en aurícula y ventrículo derechos, con caja en tejido subcutáneo pectoral izquierdo. No observo linfonodos mediastínicos aumentados de tamaño. Esqueleto torácico sin lesiones traumáticas ni infiltrativas evidentes. Reservorio subcutáneo pectoral derecho con catéter con extremo distal en vena cava superior. Nódulos tiroideos izquierdos, sin cambios.
Impresión: Nódulos pulmonares bilaterales, sin cambios significativos. Enfermedad pulmonar intersticial estable. Ateromatosis aórto-coronaria y de vasos supraaórticos.